TC de tórax

Hallazgos:
Nódulo con atrenuacion en vidrio esmerilado de 7 mm de diámetro en el segmento ápico posterior del lóbulo superior izquierdo. No se identifica otras lesiones nodulares. El árbol traqueo bronquial principal se observa permeable. No se observa linfonodos mediastínicos aumentados de tamaño. Remanente tímico en mediastino anterior.

Impresión:
Nódulo pulmonar del lóbulo superior izquierdo de naturaleza indeterminada.